Tomografía computada de tórax

Descripción de hallazgos:
Se obtiene contraste adecuado del tronco de la arteria pulmonar y sus ramas hasta nivel segmentario. No se observan defectos de llene sugerentes de trombos. Tronco de la arteria pulmonar de calibre normal. Cámaras cardiacas de tamaño normal. Relación ventrículo derecho/ventrículo izquierdo menor a 1. Árbol tráqueo-bronquial principal permeable. Aorta de trayecto y calibre normal. Pulmones bien insuflados, sin sombras de condensación ni nódulos. No se observa derrame pleural. No se observa linfonodos mediastínicos aumentados de tamaño.

Impresión:
Examen negative para tromboembolismo pulmonar.